Tomografía computada de tórax

Descripción de hallazgos:
Examen limitado por artefacto de movimiento. Tráquea permeable. Grandes vasos mediastínicos de trayecto y calibre normales, con placas de ateroma calcificadas en aorta, troncos supraaórticos y arterias coronarias. Pulmones poco insuflados. Leve engrosamiento bronquial Condensación de aspecto atelectásico de los segmentos posteriores de los lóbulos inferiores. Derrame pleural bilateral de moderada cuantía. Linfonodo paratraqueal derecho de 10 mm. Corazón de tamaño conservado. Vía venosa yugular izquierda con extremo en vena cava superior.

Impresión diagnóstica:
Derrame pleural bilateral moderado y condensación atelectásica de lóbulos inferiores Ateromatosis cálcica de aorta, troncos supraaórticos y arterias coronarias.